TOMOGRAFÍA COMPUTADA DE TÓRAX
ANTECEDENTES CLÍNICOS: Tabaquismo suspendido.
HALLAZGOS: Tráquea y bronquios permeables. No se observan focos de condensación o nódulos mayores de 4 mm. Granulomas calcificados derechos. Signos enfermedad intersticial caracterizado por opacidades lineales e interfases irregulares asociado fibrosis cortical de predominio basal y distribución heterogénea. No se observan signos de atrapamiento aéreo o micronódulos. Aorta torácica de trayecto y calibre conservado. Placas de calcio en la pared aórtica y arterias coronarias. Cambios post-cirugía de revascularización miocárdica. Corazón con prominencia del VI. No se observan adenopatías mediastínicas o hiliares. Linfonodos cervicales inferiores y axilares normales. Estructura ósea sin lesiones destructivas o infiltrativas. Suturas metálicas esternales.
IMPRESIÓN: Signos de enfermedad pulmonar intersticial fibrosa inicial con patrón de neumonía intersticial usual. Aterosclerosis aórtica y coronaria.